TC de tórax
Hallazgos: Examen técnicamente adecuado, con buena opacificación de la arteria pulmonar y sus ramas. Se observan defectos de llene centrales y dilatación compatibles con trombos, que comprometen los ramas segmentarias y algunas subsegmentarias medial del lóbulo medio, superior y basales del lóbulo inferior derecho y basal lateral del lóbulo inferior izquierdo y subsegmentarias anteriores del lóbulo superior derecho. Tronco de la arteria pulmonar de 21 mm de diámetro. Corazón de tamaño normal. Relación VD/VI < 1. Aorta de calibre normal. Ateromatosis calcificada del origen de la arteria subclavia derecha, no significativa. No se observan linfonodos mediastínicos aumentados de tamaño. Corazón de tamaño normal. Superficies pleurales y pericardio sin alteraciones. Árbol traqueo-bronquial principal permeable. Pulmones sin imágenes de condensación ni nódulos sospechosos. Esqueleto torácico sin lesiones.
Impresión: Tromboembolismo pulmonar bilateral segmentario y subsegmentario, sin signos de sobrecarga ventricular derecha.